TC de tórax

Hallazgos:
Árbol tráqueo bronquial principal permeable. Tubo traqueal bien posicionado. Atelectasias pasivas en ambas bases pulmonares, con bronquios permeables. tubo pleural izquierdo con extremo distal en región inferior del espacio pleural. Mínimo neumotórax de líquido laminar asociado, enfisema de partes blandas ipsi lateral. Grandes vasos del mediastino permeables y de calibre conservado. Escasas placas ateromatosas aórticas, calcificación severa de arteria coronaria DA. Vía venosa yugular derecha con extremo distal en vena cava superior. Sonda transesofágica con su extremo distal infradiafragmático. Corazón de tamaño normal. No observo linfonodos mediastínicos aumentados de tamaño. No se identifican lesiones óseas traumáticas ni destructivas. Nódulo calcificado en lóbulo superior izquierdo, ganglios calcificados en ese hilio pulmonar

Impresión:
Atelectasias bi basales. Leve derrame y mínimo neumotórax izquierdo. Ateromatosis aorto coronaria.